TOMOGRAFÍA COMPUTADA DE TÓRAX
DESCRIPCIÓN DE HALLAZGOS: Vía aérea principal permeable. No se observa focos de condensación ni nódulos pulmonares mayores de 5 mm. Pequeños nódulos calcificados en lóbulo inferior izquierdo y língula, benignos. Banda atelectásica en el lóbulo medio. No se observa derrame pleural. Grandes vasos mediastínicos permeables y de calibre normal, con algunas placas de ateroma hipodensas en la aorta descendente. Corazón levemente aumentado tamaño por leve dilatación auricular izquierda. Calcificación del anillo mitral. No se observa derrame pericárdico. No se identifica adenopatías mediastínicas. Glándula tiroides heterogénea. Esqueleto torácico sin lesiones destructivas.
IMPRESIÓN: Sin evidencia de diseminación secundaria. Ateromatosis aórtica.